Tomografía computada de tórax

Hallazgos:
Árbol traqueo bronquial principal permeable. A nivel traqueo superior se observa pequeña imagen sugerente de acumulo mucoso. Signos de lobectomia superior derecha, el lóbulo medio hiperinsuflado, con una broncoestenosis severa de su segmento medial. Distorsión de la arquitectura pulmonar normal, marcada por la presencia de opacidades reticulares peribroncovasculares y septales de mayor predominio periférico, con algunas opacidades nodulares de predominio periférico y basal, bronquiectasias por tracción y áreas de panalización en ambas bases pulmonares, mayor a derecha. Enfisema moderado, heterogeneo con mayor compromiso de LS. Nódulo sólido de 13 mm de diámetro mayor en lóbulo superior izquierdo Leve dilatación de la arteria pulmonar, que mide hasta 33 mm. Resto de vasos mediastínicos mayores de trayecto y calibre normales. Extensas calcificaciones parietales de aorta torácica. Signos de cirugía de revascularizacion miocardica, puentes calcificados. Linfonodo calcificado en hilio derecho. No se observan otros linfonodos mediastinicos aumentados de tamaño. Corazón de tamaño normal. Múltiples calcificaciones coronarias. Superficies pleural y pericárdica sin alteraciones. No se observa derrame pleural. Signos de fractura costal antigua a nivel de la 6ª costilla derecha.

Impresión diagnóstica:
Extenso compromiso pulmonar con patrón de enfisema asociado a fibrosis. Hiperinsuflacion de lóbulo medio por broncoestenosis. Nódulo pulmonar sólido de naturaleza indeterminada en lóbulo superior izquierdo. Leve dilatación de arteria pulmonar.